Tomografía computada de tórax

Hallazgos:
Tubo traqueal bien situado. Atelectasia y condensación de segmentos basales de ambos lóbulos inferiores. Leve derrame pleural bilateral. Banda atelectásicas en el lóbulo superior derecho. Grandes vasos de calibre conservado. Placas calcificadas en la pared aórtica. Corazón de tamaño normal. Pericardio sin alteración. Catéter de Swan Ganz con arteria pulmonar derecha. Vía venosa subclavia insinuada en aurícula derecha.

Impresión:
Condensación y atelectasia de segmentos basales de ambos lóbulos inferiores. Leve derrame pleural bilateral.